Descripción de hallazgos: Buena opacificación de la arteria pulmonar y sus ramas. No se observan defectos de llene en el árbol de arteria pulmonar compatibles con trombos. Tronco de la arteria pulmonar de 25 mm de diámetro. Cámaras cardíacas de tamaño conservado con relación de VD/VI menor a 1. Aorta de calibre normal, con ateromatosis, así como en troncos supraaórticos. No se observan linfonodos mediastínicos aumentados de tamaño. Linfonodos hiliares de 5 mm. Corazón de tamaño normal. Calcificaciones en arterias coronarias. Superficies pleurales y pericardio sin alteraciones. El árbol tráqueo bronquial principal permeable. Engrosamiento de las paredes bronquiales. Pulmones sin imágenes de condensación ni nódulos sospechosos. Enfisema centrolobulillar bilateral de predominio en lóbulos superiores. Esqueleto torácico sin alteraciones.
Impresión: Examen sin evidencias de tromboembolismo pulmonar. Enfisema pulmonar. Ateromatosis aórtica, coronaria y de troncos supraaórticos.